Tomografía computada de tórax
Hallazgos: Válvula aórtica bicúspide, Sievers tipo 1, con rafe entre los velos coronarios. Apertura sistólica amplia. Raíz aórtica tiene un diámetro de anillo: 30 x 24 mm Senos: 35 x 29 mm Unión ST: 27 x 26 mm Aorta ascendente mide 34 mm. Arco aórtico a izquierda, con secuencia de origen convencional de los troncos. Mide 21 mm en segmento transverso. Istmo aórtico de 18 mm de diámetro. Aorta descendente mide 21 mm en la unión toracoabdominal, 21 mm a nivel del tronco celíaco, 21 mm en su porción suprarrenal y 17 mm en su porción infrarrenal. Tronco pulmonar de calibre normal, mide 24 mm de diámetro. Corazón de tamaño normal. Pericardio fino. Tráquea y bronquios principales permeables. Tenue engrosamiento bronquial difuso. No se observan focos de condensación ni nódulos pulmonares sospechosos. Superficies pleurales sin alteraciones. No se observan linfonodos mayores de 10 mm. Esqueleto tóracico sin lesiones traumáticas ni destructivas.
Impresión: Válvula aórtica bicúspide,Sievers I, con apertura sistólica amplia.